Tomografía computada de tórax
Hallazgos: Traquea y bronquios permeables, de calibre conservado. Parénquima pulmonar sin focos de condensación. Nódulo de 5 mm en segmento superior del lóbulo inferior izquierdo. Opacidades lineales de aspecto cicatricial en el lóbulo inferior derecho. No se observa derrame pleural. Grandes vasos mediastínicos de trayecto y calibre conservado. Placas de calcio en la pared aórtica. Corazón de tamaño normal. Pericardio sin alteraciones. Linfonodos hiliares y mediastínicos normales. No se observan lesiones óseas destructivas. Nódulos tiroideos, el más evidente en el lado izquierdo de 12 mm.
Impresión: Pequeño nódulo pulmonar izquierdo de naturaleza indeterminada. Ateroesclerosis aórtica. Nódulos tiroideos.